Hallazgos: Tráquea y bronquios permeables. Parénquima pulmonar sin focos de condensación ni nódulos sospechosos. Superficies pleurales normales, sin derrame. Aorta torácica y arteria pulmonar de trayecto y calibre conservado. Corazón de tamaño normal. No se observan adenopatías mediastínicas o hiliares. Leve dilatación de arterias bronquiales. El esófago torácico es de grosor y calibre conservado, sin evidencia de engrosamiento parietal. Estructura ósea sin lesiones.
Impresión: Examen sin hallazgos significativos.